TC de tórax
Descripción de hallazgos: Tráquea y bronquios permeables. Parénquima pulmonar sin focos de condensación. Escasas imágenes de enfisema pulmonar. No se observan nódulos sospechosos. No se observa derrame pleural. Grandes vasos del mediastino de trayecto y calibre conservado. Corazón de tamaño normal. Pericardio sin alteraciones. Linfonodos hiliares y mediastínicos de tamaño normal. No se observan adenopatías supraclaviculares o axilares. No se observan lesiones óseas destructivas.
Impresión: Examen sin hallazgos sugerentes de diseminación secundaria en el tórax.